Informe de TC de tórax
Hallazgos: Vía aérea central permeable. Parénquima pulmonar de volumen y arquitectura conservados, sin imágenes de condensación, o nódulos. No observo derrame pleural ni pericárdico. Corazón y vasos del mediastino de calibre y trayecto normal. No observo adenopatías mediastínicas. En imagen de abdomen superior se aprecian disminución difusa de la densidad del hígado.
Impresión: No se demostró evidencia de diseminación torácica de primario conocido. Esteatosis hepática.